INFORME DE TC DE TÓRAX
HALLAZGOS: Árbol tráqueo-bronquial principal permeable. Pulmones bien insuflados, sin imágenes de condensación. Se observan dos pequeños nódulos, uno de 4 mm en segmento posterior de LSD y 3 mm en segmento lateral de lóbulo medio. No se observa derrame pleural. Grandes vasos mediastínicos de trayecto y calibre normal. Tronco de arteria pulmonar mide 25 mm. Corazón de tamaño normal. No se observa linfonodos mediastínicos aumentados de tamaño. Se observa lesión hepática hipodensa, en segmento IVA, de 34 x 28 mm, que distorsiona el contorno hepático, en segmento VIII de 15 x 27 mm y segmento V de 32 x 24 mm. Colelitiasis.
IMPRESIÓN: Pequeños nódulos pulmonares de naturaleza indeterminada. Dado su tamaño se sugiere control en 12 meses. Lesiones focales hepáticas. Se sugiere estudiar dirigidamente si clínicamente se justifica. Colelitiasis.